Tomografía computada de tórax

Descripción de hallazgos:
Árbol traqueobronquial principal permeable. Lesión excavada en el segmento apicoposterior del lóbulo superior izquierdo de 53mm en su eje mayor coronal oblicuo, con paredes de grosor variable entre 2 y 12mm, en relación a estructuras vasculares y bronquiales de este segmento, que sigue un trayecto irregular en dos planos divergentes hacia el ápice, determinando algunas atelectasias subsegmentarias, sin reacción pleural ni de la pared torácica evidente este examen. Nódulo sólido satélite 4mm en mismo segmento. La región proximal de la lesión excavada se encuentra adyacente a un bronquio subsegmentario que mide 3 mm No hay signos sugerentes de cambios inflamatorios en la vía aérea distal. y en el resto del parénquima no se observan focos de condensación. Escasos nódulos pequeños en otros lóbulos que miden menos de 4mm. Atelectasias basales lineales. Sin derrame pleural, ni alteraciones en el pericardio. Corazón de tamaño normal. Aorta torácica de trayecto y calibre normal. Placas calcificadas en arterias coronarias, origen de arteria subclavia izquierda, aorta torácica distal y abdominal. No se observan linfonodos aumentados de tamaño en mediastino. Nódulos tiroideos, el mayor de 11mm de bordes espontáneamente hiperdensos y centro hipodenso, con algunas calcificaciones parietales. No se identifican lesiones infiltrativas en esqueleto torácico. Signos de daño hepático crónico.

Impresión diagnóstica:
Lesión excavada de contorno irregular en el lóbulo superior izquierdo plantea el diagnóstico diferencial entre una neoplasia pulmonar y una lesión infecciosa. Nódulo tiroideo. Ateromatosis aortocoronaria y supraórtica.